Antecedentes: COVID Recuperado. Se compara con tomografía del 23.5.20 Hallazgos Árbol traqueobronquial principal permeble Pulmones adecuadamente insuflados Significativa disminución de las opacidades pulmonares bilaterales, persistiendo un tenue patrón de atenuación en mosaico de similar distribución al compromiso previo. No se observan imágenes de condensación ni nódulos sospechosos Sin evidencia de atrapamiento aéreo en el estudio espirado. Superficies pleurales y pericárdicas sin alteraciones. No se observa neumomediastino Corazón de tamaño normal Grandes vasos mediastínicos de calibre y trayectos normales Ateromatosis aorta descendente No se observan linfonodos mediastínicos ni hiliares aumentados de tamaño Espondilosis dorsal incipiente. No se observan lesiones óseas traumáticas ni destructivas. Abundante circulación colateral intra abdominal. Ausencia de contraste de la vena esplénica. Imagen hipodensa en la cola del páncreas. Aumento de tamaño del bazo, mide de 148 cm.
Impresión: Opacidades pulmonares residulales de neumonía viral. No es posible precisar si corresponden a lesiones residuales permanentes o en resolución Ateromatosis aórtica Esplenomegalia y circulación colateral con ausencia de contraste de vena esplénica e imagen hipodensa en cola pancreática. Se sugiere estudiar en forma dirigida con RM.